TC de tórax
Hallazgos: Árbol tráqueo-bronquial principal permeable. Grandes vasos mediastínicos de trayecto normal. El tronco de la arteria pulmonar principal mide 34 mm Pulmones bien insuflados, sin sombras de condensación ni nódulos. Patrón reticular de distribución subpleural con bronquioloectasias por tracción y áreas de panalización en segmentos superiores y basal posteriores de ambos lóbulos inferiores compatibles con fibrosis No se observa derrame pleural. Linfonodos mediastínicos de tamaño normal. Corazón de tamaño límite superior. Moderado derrame pericárdico Masa de partes blandas cervical derecha que hace cuerpo con la glándula tiroides. Se sugiere evaluar con ecotomografía
Impresión: Enfermedad pulmonar intersticial con signos de fibrosis asociada a colagenopatía. Signos de hipertensión pulmonar Derrame pericárdico moderado.